HALLAZGOS: Se instalado una cánula de traqueotomía bien posicionada. Pequeña burbuja aérea en situación retroesternal. Secreciones mucosas en bronquio fuente derecho e intermedio, que han disminuido respecto a estudio previo, observándose permeables los segmentos bronquiales distales. Significativa disminución del compromiso pulmonar bilateral determinado por consolidaciones, persistiendo imágenes de condensación en las regiones centrales del lóbulo superior derecho y en la periferia del lóbulo inferior derecho, así como imágenes de relleno alveolar y vidrio esmerilado hacia el aspecto posterior del campo pulmonar izquierdo. Disminución del hemotórax derecho, aún de leve a moderada cuantía. Se ha resuelto el derrame pleural izquierdo. Corazón aumentado de tamaño. Prácticamente se ha resuelto el derrame pericárdico, siendo actualmente laminar. Grandes vasos mediastínicos de trayecto y calibre conservados. Disminución significativa del hematoma cervical derecho, que se insinúa hacia el mediastino en situación paratraqueal derecha. Múltiples adenopatías cervicales, supraclaviculares, axilares, retropectorales y mediastínicas, algunas de las cuales han disminuido de tamaño, particularmente las axilares, retropectorales y para aórticas. Fractura esternal reciente sin cambios. Vías venosas centrales izquierdas con sus extremos en vena cava superior y atrio derecho. Sonda de alimentación con extremo infradiafragmático. Persisten los extensos cambios edematosos del tejido celular subcutáneo de la pared torácica. Resto del estudio sin nuevos hallazgos.
IMPRESIÓN DIAGNÓSTICA: Disminución de tamaño de algunas adenopatías torácicas. Significativa disminución de las opacidades pulmonares. Leve a moderado hemotórax derecho, de menor cuantía. Se han resuelto los derrames pericárdico y pleural izquierdo. Hematoma cervical con extensión intratorácica, de menor tamaño. Mínimo neumomediastino, pudiera estar en contexto de instalación de cánula traqueal.